TC de tórax

Hallazgos:
Árbol traqueo-bronquial principal permeable, con algunas secreciones bronquiales que se movilizan en adquisición post tos. Trazas de enfisema centrolobulillar. No se observan imágenes de condensación. Nódulos pulmonares bilaterales, de distribución aleatoria, compatible con implantes secundarios, el de mayor tamaño en el segmento anterior del lóbulo superior izquierdo mide 8 mm (imágenes 31, 40, 60, 71, 109, 149, 203 y 238). Superficies pleurales y pericardio sin alteraciones. Corazón de tamaño normal. Grandes vasos mediastínicos de trayecto y calibre normales. Ateromatosis parcialmente calcificada de la aorta torácica. No se observan linfonodos mediastínicos aumentados de tamaño.

Impresión diagnóstica:
Nódulos pulmonares bilaterales, compatibles con implantes secundarios.